Hallazgos: Árbol traqueo-bronquial principal permeable. Engrosamiento parietal bronquial hiliar bilateral, de contorno liso, concéntrico y bien delimitado, con mayor compromiso de los bronquios lobares y segmentarios para el lóbulo medio, de similar cuantía que en estudio previo, con estenosis en el origen de bronquios segmentarios. Dos pequeños focos de condensación peribronquiales en el segmento ápico posterior de similar tamaño y densidad en estudio previos. No han aparecido otros focos de condensación. Superficies pleurales y pericardio sin alteraciones. Corazón de tamaño normal. Grandes vasos mediastínicos de trayecto y calibre normales. No se observan linfonodos mediastínicos aumentados de tamaño. Esqueleto torácico sin lesiones agresivas.
Impresión: Signos de enfermedad inflamatoria de la vía aérea asociado a dos pequeños focos de condensación en el lóbulo superior izquierdo. Dentro de las posibilidades diagnósticas se podría mencionar un compromiso infeccioso vs vasculitis. Se sugiere considerar estudio histológico.